Tomografía computada de tórax

Hallazgos:
Se logra adecuado contraste a nivel de arteria pulmonar y ramas segmentarias. No se observan defectos de llene sugerentes de trombos. Arteria pulmonar a nivel de la bifurcación de calibre aumentado, mide hasta 33 mm. Cámaras cardiacas de tamaño normal, sin desviación de septo y con relación VD/VI menor a 1. Leve derrame pericárdico. Árbol tráqueo-bronquial principal permeable. Grandes vasos mediastínicos de trayecto y calibre normal. Placas de ateromatosis cálcica en arco aórtico y en arteria coronaria descendente anterior. No se observa disección aórtica, hematoma intramural ni úlcera penetrante. Diámetros de aorta: · Anillo: 19 mm · Senos:28 mm · Unión sinotubular: 24 mm · Aorta ascendente: 28 mm · Aorta descendente: 22 mm. Pulmones bien insuflados, sin imágenes de condensación. Nódulos pulmonares sólidos(tres) de 4 mm en los segmentos apical del LSD y anterior del LII. No se observa derrame pleural. No se observa linfonodos mediastínicos aumentados de tamaño. En los cortes abdominals se observan lesiones de aspecto quísticas hepáticas, la mayor en el lóbulo derecho de 7 cms, leve dilatación de la vía biliar intra y extrahepática, de hasta 12 mm a nivel del colédoco proximal, sin factor obstructivo evidente. Nódulo tiroideos, de hasta 12 mm. Espondilosis dorsal.

Impresión:
Examen negativo para tromboembolismo pulmonar y síndrome aórtico agudo. Nódulos pulmonares de características indeterminadas Ateromatosis aórtica y coronarias. Leve derrame pericárdico. Leve dilatación de la vía biliar intra y extrahepática, sin factor obstructivo evidente Quistes hepáticos. Nódulos tiroideos.